TC de tórax

Hallazgos:
Artefactos de movimiento y adquisición en espiración. Desviación del mediastino a izquierda. Tráquea permeable. Ocupación por contenido hipodenso en bronquio fuente izquierdo que presenta pared engrosada y leve realce con el medio de contraste. Severo enfisema pulmonar, con grandes bulas, especialmente en lóbulo inferior derecho. Atelectasia global de pulmón izquierdo con extensas áreas hipodensas, algunas más definidas y que en el lóbulo inferior izquierdo está comunicado a cavidad pleural, la que presenta líquido y gas y engrosamiento difuso. No se puede descartar una lesión neoplásica subyacente. Cambios postquirúrgicos apicales izquierdos. Nódulo de 6 mm en el segmento anterior del lóbulo inferior derecho (imagen 117). Derrame pleural izquierdo moderado. Pericardio sin alteraciones. Corazón de tamaño normal. Ateromatosis aórtica y de arterias coronarias. Tronco de la arteria pulmonar de 30 mm y dilatación de ramas izquierdas. Resto de grandes vasos mediastínicos de trayecto y calibre normales. Adenopatías paratraqueales superiores e inferiores izquierdas e hiliares izquierdas de hasta 13 mm. Esqueleto torácico sin lesiones traumáticas ni infiltrativas evidentes.

Impresión diagnóstica:
Atelectasia pulmonar izquierda de predominio en lóbulo inferior con signos de absceso, fístula broncopleural y empiema pleural. Signos de obstrucción bronquial izquierda. Cambios postquirúrgicos apicales izquierdos. Dilatación del tronco de la arteria pulmonar y de ramas izquierdas. Derrame pleural izquierdo moderado. Adenopatías mediastínicas e hiliares izquierdas. Severo enfisema pulmonar. Nódulo pulmonar derecho de naturaleza indeterminada. Ateromatosis aórtica y de arterias coronarias.